TC DE TÓRAX

HALLAZGOS:
Árbol traqueo-bronquial principal permeable. No se observa imágenes de condensación ni nódulos pulmonares de morfología sospechosa. Trazas de enfisema centrolobulillar. Superficies pleurales y pericardio sin alteraciones. Corazón de tamaño normal. Grandes vasos mediastínicos de trayecto y calibre normales. No se observan linfonodos mediastínicos aumentados de tamaño. Lesión hipodensa, de aspecto no agresivo, de 11mm, en el cuerpo vertebral de D9, sin cambios significativos respecto a estudio previo. Nódulos hipodensos tiroideos bilaterales.

IMPRESIÓN:
Sin evidencias de diseminación torácica. Nódulos tiroideos.